TC de tórax
Hallazgos: Árbol tráqueo-bronquial principal permeable, con calcificaciones en traquea y bronquios principales. Grandes vasos mediastínicos de trayecto y calibre normal. Tronco de arteria pulmonar de calibre normal, mide 21 mm. Pulmones bien insuflados, sin imágenes de condensación. Persisten nódulos calcificados, de 2 mm en los segmento anterior del LSI; en el segmento apicoposterior del LSI y segmento medial del LMD, sin cambios respecto a examen previo, benignos. No se observa derrame pleural. Nódulo sólido basal posterior izquierdo, adosado a la superficie pleural, actualmente de 6mm, sin cambios significativos respecto a examen previo. No se observa linfonodos mediastínicos aumentados de tamaño. Corazón de tamaño conservado. No se observa derrame pericárdico. Calcificaciones parietales del arco aórtico y aorta descendente. Tiroides aumentada de tamaño en forma difusa.
Impresión: Nódulo sólido basal izquierdo, adosado a la superficie pleural, de naturaleza indeterminada, sin cambios significativos respecto a examen previo. Posiblemente corresponde a linfonodo intrapulmonar. Nódulos pulmonares calcificados, benignos. Ateromatosis calcica aortica. Bocio difuso, que se sugiere estudiar en forma dirigida.